Hallazgos:
Árbol traqueo- bronquial principal permeable. No se observa focos de condensación. Nódulo subsólido de 6 mm en segmento apical del lóbulo inferior izquierdo (imagen 204). Pequeño nódulo calcificado de 2 mm. en lóbulo inferior izquierdo, benigno. Opacidad pulmonar apical derecha de aspecto atelectásico. Superficies pleurales y pericardio sin alteraciones. Corazón de tamaño normal. Grandes vasos mediastínicos de trayecto y calibre normales. Placas parcialmente calcificadas aisladas en aorta descendente. No se observan linfonodos mediastínicos aumentadas de tamaño. Esqueleto torácico sin lesiones traumáticas ni destructivas. Dos nódulos tiroideos de 8 y 9 mm.

Impresión:
Nódulo subsólido pulmonar en lóbulo inferior izquierdo. Se sugiere control en tres meses. Nódulos tiroideos derechos.